INFORME DE TC DE TÓRAX

HALLAZGOS:
Vía aérea principal permeable. Trazas enfisema pulmonar centroacinar. No se observa focos de condensación ni nódulos pulmonares. Tampoco derrame pleural. Grandes vasos mediastínicos permeables y de calibre normal. Algunas placas de ateroma calcificadas y no calcificadas en la aorta. Reservorio de quimioterapia subcutáneo pectoral derecho con extremo de catéter en vena cava superior. Corazón de tamaño normal, no se observa derrame pericárdico. No se identificaron adenopatías. Sin lesiones óseas de carácter agresivo.

IMPRESIÓN DIAGNÓSTICA:
Sin evidencia de diseminación torácica.